TC de tórax
Hallazgos: Árbol traqueobronquial principal permeable. Pulmones adecuadamente insuflados, sin imágenes de condensación. Opacidad nodular de 10 X 5 mm de diámetro medido en el eje coronal, de bordes irregulares, en el segmento basal anterior del lóbulo inferior derecho, adyacente al diafragma, de leve mayor tamaño respecto a estudio de abdomen y pelvis del año 2011. Superficies pleurales y pericardio sin alteraciones. Corazón de tamaño normal. Grandes vasos mediastínicos de trayecto y calibre normales. La arteria pulmonar mide 26 mm de diámetro. Ateromatosis aórtica calcificada. No se observan linfonodos mediastínicos aumentados de tamaño. Linfonodo calcificado en región subcarinal derecha. Pequeño foco de enostosis en el cuerpo de la 8° vértebra dorsal. Cambios degenerativos en columna dorsal.
Impresión: Opacidad nodular basal derecha inespecífica, de tamaño levemente mayor que en un estudio del año 2011. Ateromatosis aórtica.